TC de tórax
Hallazgos: Árbol traqueobronquial principal permeable. En el espacio retrotraqueal a nivel del orificio torácico superior se identifica una imagen quística multilobulada, tabicada y de densidad de aire, de 22mm de longitud craneocaudal y 15mm de diámetro mayor, que impresiona estar comunicada con la tráquea. Pulmones adecuadamente insuflados. Se identifican dos focos de condensación subpleurales en el segmento apicoposterior del lóbulo superior izquierdo, con algunas calcificaciones centrales y retracción de la superficie pleural. Se asocia a disminución de volumen del pulmón adyacente y bronquiolectasias por tracción. No se observan nódulos centrolobulillares con lesiones cavitadas. No hay evidencias de invasión de la pared torácica. Superficies pleurales y pericardio sin alteraciones. Corazón de tamaño normal. Grandes vasos mediastínicos de trayecto y calibre normales. Timo aumentado de tamaño, de morfología conservada, sin efecto de masa. Placas ateromatosas en el cayado de la aorta. No se observan linfonodos mediastínicos aumentados de tamaño. Pequeña hernia hiatal. Esqueleto torácico sin lesiones traumáticas ni infiltrados evidentes.
Impresión: Focos de ocupación de espacio aéreo periférico en el lóbulo superior izquierdo asociado disminución de volumen y bronquiectasias, de aspecto cicatricial. No se observan signos sugerentes de malignidad o actividad tuberculosa. Traqueocele como hallazgo incidental. Ateromatosis cálcica aortica. Se sugiere control radiológico.